INFORME DE TC DE TÓRAX
HALLAZGOS: Se obtuvo buena representación del tronco y las ramas de la arteria pulmonar. No se observan defectos de llenado sugerentes de trombos. Calibre del tronco de la arteria pulmonar dentro de límites normales. La relación entre el diámetro del ventrículo derecho y el ventrículo izquierdo es menor a 1. Corazón aumentado de tamaño. Se observan algunos focos de vidrio esmerilado en lóbulo superior izquierdo. Engrosamiento pleural en lóbulo superior derecho, con aspecto de colección sub pleural, la que impresiona comunicarse con la colección retro esternal antes descrita. Alambres de cerclaje esternal impresionan continuos Moderado derrame pleural derecho asociado a atelectasias basales ipsilaterales, leve derrame pleural izquierdo. Colección retro esternal heterogénea, con algunas pequeñas burbujas en su interior, de hasta 3.5 cm de diámetro, de aspecto hemático, que se prolonga por toda la extensión del esternon, como cambios post quirúrgicos. Clips de revascularización coronaria.
IMPRESIÓN: Examen sin evidencias de tromboembolismo pulmonar. Colección retro esternal de aspecto hemático, probablemente como cambio post quirúrgico reciente. Derrame pleural bilateral, mayor a derecha, asociado a atelectasias basales derechas. Engrosamiento pleural derecho, con aspecto de colección sub pleural, que aparentemente depende de la colección retro esternal antes descrita. Cardiomegalia.